Tomografía computada de tórax
Descripción de hallazgos: Árbol traqueo-bronquial principal permeable. Derrame pleural bilateral de leve cuantía, levemente mayor Parénquima pulmonar sin imágenes de condensación. Pequeño nódulo de 5 mm, en segmento basal posterior del LII. Bandas atelectásicas subsegmentarias lingulares, del lóbulo medio y bibasales. Leve engrosamiento septal de ambos lóbulos inferiores. Corazón de tamaño normal. Derrame pericárdico laminar. Grandes vasos mediastínicos de trayecto y calibre normales. Origen común del tronco braquiocefálico derecho y la carótida interna izquierda. Calcificaciones parietales de la aorta y sus ramas coronarias y tronco supraaórticos. No se observan linfonodos mediastínicos aumentados de tamaño. Tiroides heterogénea, con algunos focos hipodensos a izquierda. Esqueleto torácico sin lesiones óseas destructivas. Aumento de la densidad del tejido adiposo de la pared torácica inferior, sugerente de edema.
Impresión: Nódulo pulmonar basal izquierdo, de aspecto indeterminado. Leve derrame pleural bilateral y mínimo pericárdico. Ateromatosis aortocoronaria.